Tomografía computada de tórax

Descripción de hallazgos:
Examen limitado por artefacto de movimiento respiratorio y adquisición en espiración. Vía aérea principal permeable, con algunas secreciones en el bronquio fuente izquierdo. Engrosamiento difuso de las paredes bronquiales. No se observa focos de condensación. Nódulo subpleural de 6 mm en el segmento superior del lóbulo inferior derecho (imagen 121) y nódulo sólido de 5 mm en el segmento medial del lóbulo medio (imagen 146), sin cambios. Otros pequeños nódulos pulmonares bilaterales de predominio periférico no mayores de 3 mm, también sin cambios. No han aparecido otros nódulos. Dos pequeñas imágenes quísticas pulmonares de 3 mm en el lóbulo medio (imagen 146) y en el segmento superior del lóbulo inferior derecho (imagen 120), sin variaciones. No se observa derrame pleural. Superficie pleural lisa. Grandes vasos mediastínicos de calibre normal. Corazón de tamaño normal, sin derrame pericárdico. Calcificaciones en arterias coronarias. No se observa adenopatías mediastínicas. Esqueleto torácico sin lesiones destructivas.

Impresión:
Pequeños nódulos pulmonares bilaterales, estables. Ateromatosis coronaria.